Tomografía computada de tórax

Descripción de hallazgos:
Se logra adecuado contraste a nivel de arteria pulmonar y ramas segmentarias. No se observan defectos de llene sugerentes de trombos en sistema arterial pulmonar. Arteria pulmonar a nivel de la bifurcación de calibre normal, mide 28 mm. Cámaras cardiacas de tamaño normal, sin desviación de septo y con relación VD/VI menor a 1. Calcificaciones en el plano valvular aórtico. Trombosis de vena yugular interna, vena subclavia y tronco braquiocefálico izquierdos hasta su llegada a la vena cava superior, sin evidenciar compromiso de esta. Aumento de la atenuación del tejido adiposo en región axilar izquierda asociada a imagen nodular de 25mm, posiblemente una adenopatía. Árbol tráqueo-bronquial principal permeable. Grandes vasos mediastínicos de trayecto y calibre normal. Ateromatosis aórtica. Pulmones bien insuflados, sin imágenes de condensación. Nódulo de 14 mm espiculado en segmento apical de LSD, que ha aumentado de tamaño respecto a estudio de 27/05/2013. No se observa derrame pleural. No se observa linfonodos mediastínicos aumentados de tamaño. Catéter venoso con extremo distal en vena cava superior. Cambios degenerativos en columna dorsal.

Impresión:
Examen negativo para tromboembolismo pulmonar. Trombosis de vena yugular interna, vena subclavia y tronco braquiocefálico venoso izquierdos. Cambios de aspecto inflamatorio y probable adenopatía axilar izquierda. Lesión nodular de aspecto neoplásico en LSD que ha aumentado de tamaño respecto a estudio previo. Ateromatosis aórtica. Calcificaciones en el plano valvular aórtico.